Descripción de hallazgos:
Árbol traqueo bronquial principal permeable. Engrosamiento pleural basal posterior izquierdo, asociado a leve derrame pleural, con densidad liquida, con presencia algunos clips metálicos. Persiste opacidad pulmonar focal de hasta 15 mm. en el segmento posterior del lóbulo superior derecho (imagen 55), sin cambios. Pequeños nódulos pulmonares en el segmento anterior del lóbulo superior derecho (imagen 59) y en el segmento anterior de lóbulo superior izquierdo (imagen 32) sin cambios. No han aparecido nuevos nódulos. Opacidad pleuropulmonar periférica en el segmento lingular inferior y atelectasias subsegmentarias basal lateral izquierdas, sin cambios. Grandes vasos mediastínicos de calibre y trayecto normal. La aorta ascendente mide 34 mm y el tronco de la arteria pulmonar mide 20 mm. Corazón de tamaño normal. Pericardio fino. Calcificaciones coronarias. No se observa linfonodos mediastínicos aumentados de tamaño. Puente óseo entre sexto y séptico arcos costales izquierdos en sus segmentos posteriores. Catéter central derecho con extremo distal insinuado en aurícula derecha.

Impresión diagnóstica:
Engrosamiento focal pleural basal izquierdo, asociado a leve derrame pleural ipsilateral, posiblemente en contexto post quirúrgico. Pequeños nódulos y opacidades focales pulmonar bilaterales sin cambios. Resto sin variaciones significativas.